Informe de TC de tórax
Descripción de hallazgos: Vía aérea principal permeable. No se identifican focos de condensación ni nódulos sospechosos. Bandas atelectásicas en ambos segmentos posteriores de lóbulos inferiores. Engrosamiento liso de las septos y del plano cisural, de aspecto congestivo. Leve derrame pleural a izquierda y mínimo derecha, sin signos de loculación. No se identifica neumotórax. Corazón de tamaño normal. Grandes vasos mediastínicos de trayecto y calibre normales. Adenopatías paraesofágicas de hasta 14mm, para-aórtica del ligamento pulmonar a izquierda e hiliar derecha de hasta 11 mm. Pequeñas adenopatía en receso costofrénico anterior derecho y retrocrurales de hasta 6 mm. Esqueleto óseo torácico sin lesiones destructivas. Cambios degenerativos en columna dorsal.
Impresión diagnóstica: Adenopatías paraesofágicas, del ligamento pulmonar e hiliar derecho. Signos de congestión pulmonar. Leve derrame pleural izquierdo y mínimo derecho.